TC de tórax
Descripción de hallazgos: Vía aérea central permeable. Parénquima pulmonar de volumen y arquitectura conservados, sin áreas de condensación ni signos de enfermedad intersticial. Nódulos de menos de 4 mm en lóbulo inferior izquierdo, subpleurales (imagen 230, 225) que no han variado respecto al estudio previo. Corazón y vasos mediastínicos de calibre y trayecto normal, no observo adenopatías mediastínicas. No hay lesión ósea traumática, ni destructiva. La superficie pleural, y el pericardio no muestran alteraciones.
Impresión diagnóstica: Sin evidencia de diseminación torácica. Nódulos pulmonares con características de linfonodo, sin cambios.